Tomografía computada de tórax
Descripción de hallazgos: Examen técnicamente adecuado, con buena opacificación de la arteria pulmonar y sus ramas. No se observan defectos de llene en el árbol arterial pulmonar compatibles con trombos. Tronco de la arteria pulmonar de 27 mm de diámetro. Corazón aumentado de tamaño a expensas de cavidades cardíacas izquierdas, con relación VD/VI < 1. Grandes vasos mediastínicos de calibre y trayecto normales. Catéter yugular derecho con extremo distal en VCS. Extensa ateromatosis de la aorta torácica y coronarias. No se observa adenopatías mediastínicas. Moderado derrame pleural bilateral, de mayor cuantía a derecha. Pericardio sin alteraciones. Árbol traqueo-bronquial principal permeable. Pequeño traqueocele en aspecto póstero lateral derecho. Atelectasias pasivas de los segmentos basales del LID y basal posterior del LII. Imágenes de vidrio esmerilado en el LID y algunas de menor tamaño en el LII sugerentes de edema pulmonar. Nódulo pulmonar en el segmento anterior del LII (imagen 191) de 5 mm de diámetro. Suturas de esternotomía bien alineadas, continuas. Esqueleto torácico sin lesiones traumáticas recientes ni infiltrativas evidentes. Nódulos en ambos lóbulos tiroideos, hipodensos algunos de ellos con calcificaciones, el de mayor tamaño mide 14 mm a derecha. En imágenes de abdomen superior se observa leve cantidad de líquido perihepático.
Impresión: Examen sin evidencias de tromboembolismo pulmonar. Cardiomegalia. Derrame pleural bilateral, de mayor cuantía a derecha. Atelectasias pasivas bibasales, de mayor extensión a derecha. Nódulo pulmonar izquierdo de naturaleza indeterminada. Leve ascitis, probablemente residual Nódulos tiroideos bilaterales. Extensa ateromatosis aórtica y de arterias coronarias.